Hallazgos:
Tráquea permeable, con escaso contenido de partes blandas en zona declive. Pulmones hipoinsuflados. Reticulaciones basales posteriores derechas, probablemente por hipoventilación. Engrosamiento septal y peribronquial en lóbulos inferiores y levemente de cisuras. Áreas de mosaico de perfusión en lóbulo medio, língula y lóbulo inferior izquierdo, con leve aumento de tamaño de los vasos arteriales. No se observa foco de condensación. Grandes vasos mediastínicos de trayecto y calibre normal. La arteria pulmonar mide 25 mm. La rama izquierda de la arteria pulmonar y la del lóbulo inferior ipsilateral presentan imagen hipodensa excéntrica compatible con trombo que ocupa aproximadamente el 50% del lumen. La arteria para el lóbulo inferior derecho presenta imágenes de similares características. Numerosas placas ateromatosas mixtas aórticas algunas con signos de ulceración. No se observa derrame pleural. No se observa linfonodos mediastínicos, hiliares o parietales aumentados de tamaño. Corazón de tamaño aumentado. No se observa derrame pericárdico. Calcificaciones valvulares.

Impresión:
Signos de tromboembolismo pulmonar de aspecto crónico. Sin evidencias de trombo embolismo agudo. Ateromatosis aórtica con placas con signos de ulceración. Leve cardiomegalia.